Informe de TC de tórax
Descripción de hallazgos: Aorta torácica de calibre y trayecto normales. Las medidas de la raíz aórtica en tres cámaras son las siguientes: plano valvular 18 mm, región sinusal 37 mm, unión sinotubular 26 mm, aorta ascendente de 30 mm. Placas de ateroma parcialmente calcificadas calcificadas en arco aórtico, aorta descendente, vasos supraaórticos. Extensas calcificaciones coronarias. El resto de los grandes vasos mediastínicos también son de trayecto y calibre normal. Árbol tráqueo-bronquial principal permeable, con leve dilatación bronquial en los lóbulos inferiores. No se observa imágenes de condensación ni nódulos sospechosos. Pleura sin alteraciones. Corazón de levemente aumentado a expensas de la aurícula izquierda. Pericardio sin alteraciones. Nódulo hipodenso tiroideo derecho de 10 mm. No se observa linfonodos mediastínicos aumentados de tamaño. Esqueleto óseo sin lesiones infiltrativas.
Impresión diagnóstica: Ateromatosis de aorta en el arco y aorta descendente y de arterias coronarias. Bronquiectasias de lóbulos inferiores. Pequeño nódulo tiroideo derecho.